TC de tórax

Hallazgos:
Tráquea y bronquios permeables, de calibre conservado. Parénquima pulmonar sin focos de condensación ni nódulos sospechosos. Leve derrame pleural izquierdo con densidad en rango líquido, sin signos de tabicación. Numerosos nódulos pleurales izquierdos que tapizan la superficie de la pleura y son más evidentes en la cisura mayor. Grandes vasos del mediastino de trayecto y calibre conservado. Placas de ateroma en la pared aórtica. Corazón de tamaño normal. No se observan linfonodos mediastínicos aumentados de tamaño. No se observan adenopatías hiliares. Glándula tiroidea aumentada de volumen y estructura heterogénea. No se identifican adenopatías supraclaviculares y/o axilares. No se observan lesiones óseas destructivas.

Impresión diagnóstica:
Leve derrame pleural izquierdo y numerosos nódulos pleurales, hallazgos que sugieren un compromiso neoplásico secundario. Se sugiere estudio histológico.